Tomografía computada de tórax

Descripción de hallazgos:
Vía aérea central permeable. Nódulo pulmonar en segmento basal posterior izquierdo de 4 mm, sin cambio de tamaño significativo respecto a estudio previo. Leve enfisema paraseptal. Grandes vasos de trayecto y calibre normales. No se observa derrame pleural. No se observan linfonodos mediastínicos aumentados de tamaño Corazón de tamaño normal. Tiroides de contornos lobulados con nódulos hipodensos asociados a calcificación.

Impresión diagnóstica:
Pequeño nódulo pulmonar basal izquierdo de naturaleza indeterminada, sin cambios significativos. Nódulos tiroideos asociados a calcificación. Se sugiere estudio dirigido.